TC de tórax

Hallazgos:
Árbol tráqueo-bronquial principal permeable. Grandes vasos mediastínicos de trayecto y calibre normal. Pulmones bien insuflados. Opacidades pulmonares en vidrio esmerilado basales bilaterales inespecíficas. En el parénquima pulmonar se observan nódulos pulmonares los cuales se describen en la siguiente tabla: Localización Tamaño (mm) Tipo Segmento posterior LSD 3 Sólido Segmento anteromedial LII 6 Sólido Pequeñas imágenes atelectásicas basales izquierdas. No se observa derrame pleural. No se observa linfonodos mediastínicos aumentados de tamaño. Corazón de tamaño normal.

Impresión:
Nódulos pulmonares de naturaleza indeterminada. Particularmente el de mayor tamaño es sospechoso de corresponder a un implante secundario. Opacidades basales en vidrio esmerilado de etiologia incierta ¿Inflamatorio? ¿Reacción adversa a tratamiento?